TC de tórax

Descripción de hallazgos:
Examen espirado y con artefacto de movimiento respiratorio. Árbol traqueo-bronquial principal permeable, con algunas imágenes de impactación mucosa periféricas y escasas bronquiectasias en el lóbulo inferior izquierdo. Pulmones sin imágenes de condensación. Pequeños nódulos pulmonares en los segmentos anteriores de los lóbulos superiores y del segmento lateral del LM no presentan variaciones significativas. No han aparecido otros nódulos. No aparecido derrame pleural. Pericardio sin alteraciones. Corazón de tamaño normal. Una de las adenopatías paraesofágicas izquierdas ubicada inmediatamente cefálico a la unión esofagogástrica ha reducido la vena en su tamaño, mide actualmente 9 mm (previamente 12 mm). El resto de las adenopatías paraesofágicas se encuentran estables en tamaño y número. No se identifica otras adenopatías. Esqueleto torácico sin lesiones destructivas ni infiltrativas evidentes. Leve dilatación del tercio medio del esófago torácico, similar a estudio previo. Reservorio de quimioterapia región pectoral izquierda con catéter con extremo distal en vena braquiocefálica izquierda, la que muestra signos de trombosis venosa crónica que se extiende a la vena yugular interna del mismo lado. El resto de los grandes vasos mediastínicos no presenta alteraciones.

Impresión:
Pequeños nódulos pulmonares bilaterales, sin variaciones respecto estudio previo. Reducción de tamaño de una de las adenopatías paraesofágicas izquierdas. Resto del examen sin cambios significativos.